Informe de TC de tórax

Hallazgos:
Árbol traqueo-bronquial principal permeable. Aumento de tamaño de la masa sólida en el segmento superior del lóbulo inferior izquierdo, mide actualmente 44 mm en su diámetro mayor en el plano axial (serie 2, imagen 156). Resolución parcial del foco de condensación periférico adyacente a la masa, delimitándose sin embargo en su aspecto más caudal una opacidad nodular espiculada de 15 mm con broncograma. y un área de atenuación en vidrio esmerilado asociado a engrosamiento septal de 22 mm. Moderado enfisema pulmonar centroacinar no confluente y paraseptal, sin cambios. El compromiso intersticial caracterizado por retículo en bases pulmonares asociado a tenue vidrio esmerilado y bronquioloectasias por tracción, sin cambios. No se ha agregado panalización. Ya no se observa el nódulo espiculado del segmento anterior del LSD (respecto a estudio de marzo de 2018). Pequeño linfonodo de 3 mm también en lóbulo superior derecho, sin cambios. No se identificaron otros nódulos mayores de 5 mm. Se ha resuelto el derrame pleural y la mayoría de las atelectasias subsegmentarias bibasales. Corazón de tamaño normal. Arteria pulmonar de calibre conservado. Aorta de calibre de conservado, con múltiples placas de ateroma hipodensas de superficie irregular, particularmente una en el origen de la arteria subclavia izquierda con signos de ulceración, sin cambios significativos. Secuela trombótica en vena yugular interna derecha. Han aumentado de tamaño la adenopatía paratraqueal superior derecha, que mide 46 mm (antes 30 mm), infiltra la pared traqueal y comprime la vena braquiocefálica sin amputarla. También han aumentado de tamaño las adenopatías subaórtica de 14 mm, hiliar izquierda de 13 mm, supraclavicular izquierda de 12 mm y las retrocurales bilaterales hasta 9 mm. Persisten las adenopatías subcarinal de 15 mm y las de ambas cadenas mamarias de hasta 6 mm, con leve incremento de tamaño de estas últimas. Disminución de tamaño de las adenopatías axilares derechas, que miden hasta 7 mm. Lesión ósea de aspecto secundario y fractura en cuerpo vertebral de T8 con fijación posterior transpedicular, sin cambios. No se han agregado nuevas lesiones óseas en el esqueleto torácico. Se ha retirado el catéter venoso derecho.

Impresión:
Aumento de tamaño de la masa en lóbulo inferior izquierdo. Resolución del foco de condensación del lóbulo inferior derecho, definiéndose en control actual un nódulo espiculado y una opacidad nodular en vidrio esmerilado posiblemente de aspecto secundario. Aumento de tamaño de las adenopatías mediastínicas. Disminución de tamaño de las adenopatías axilares derechas. Resolución del derrame pleural bilateral y de algunas atelectasias subsegmentarias bibasales. El resto del estudio sin cambios significativos.